Informe de TC de tórax

Antecedentes:
Disnea, nódulo pulmonar izquierdo. Se cuenta con estudios de agosto de 2014 para comparar.

Hallazgos:
Árbol traqueo- bronquial principal permeable con engrosamiento parietal difuso. No se identifica foco de condensación ni nódulos sospechosos. Nódulo subpleural lingular izquierdo de similares características que estudio de agosto de 2014, mide 7 mm. Nódulo calcificado en el segmento posterior del lóbulo superior derecho, benigno. No se identifica derrame pleural ni pericárdico. Corazón de tamaño normal. Calcificación de la válvula aórtica y de arterias coronarias. Grandes vasos mediastínicos de trayecto y calibre normales, con algunas placas ateromatosas aórticas. No se identifica adenopatías mediastínicas ni hiliares. No se identifica lesiones destructivas en el tórax. Espondilosis y calcificación de ligamento longitudinal anterior vertebral, que puede estar en contexto de una hiperostosis esquelética idiopática difusa. Hernia diafragmática posterior derecha pequeña, de contenido graso. Colelitiasis. Lesión hipodensa del tercio medio del riñón izquierdo.

Impresión:
Nódulo subpleural izquierdo, sin cambios desde 2014. Ateromatosis aortocoronaria. Colelitiasis. Lesión hipodensa en el riñón izquierdo que puede corresponder un quiste, se sugiere estudio dirigido.